Hallazgos: Vía aérea central permeable. Estructuras vasculares mediastínicas de trayecto y calibre normales. No se observa linfonodos mediastínicos aumentados de tamaño. Corazón de tamaño normal. Pericardio fino. Finas bandas densas de aspecto residual en el segmento basal posterior y lateral de lóbulo inferior derecho. Superficie pleural lisa.
Impresión: Sin imagen sugerente de neumonía. Densidades lineales de aspecto residual en el lóbulo inferior derecho.